Hallazgos:
Tráquea y bronquios principales permeables. Pulmones poco insuflados, con bandas atelectásicas en ambas bases pulmonares, persisten nódulos pulmonares bilaterales, los que presentan similar número y tamaño al comparar con estudio previo disponible. Corazón y grandes vasos del mediastino de calibre y trayecto normales, no se demostró adenopatías. No hay derrame pleural ni pericárdico. Reservorio de quimioterapia en pared torácica superior derecha con extremo distal de catéter en VCS. No se observa adenopatías mediastínicas. Corazón de tamaño normal. Calcificaciones a nivel del arco aórtico. No observo lesiones en la pleura.

Impresión:
Nódulos pulmonares bilaterales, estables. Ateromatosis aórtica.